Tomografía computada de tórax

Hallazgos:
Árbol traqueo-bronquial principal permeable. No se observan imágenes de condensación. Se observan al menos 10 nódulos pulmonares pequeños, el mayor de ellos de 7 mm ubicado en el lóbulo inferior derecho (imagen 230). El resto de los nódulos mide hasta 4 mm y sin cambios en comparación con estudio anterior. Superficies pleurales y pericardio sin alteraciones. Corazón de tamaño normal. Grandes vasos mediastínicos de trayecto y calibre normales. No se observan linfonodos mediastínicos o hiliares aumentados de tamaño. No se observan lesiones traumáticas ni infiltrativas evidentes. Espondilosis dorsal. Foco de enostosis en cabeza humeral izquierda. Reservorio de quimioterapia en región superior derecha del tórax con catéter con extremo distal insinuado en aurícula derecha.

Impresión:
Nódulos pulmonares sin cambios.